Hallazgos: Árbol traqueo-bronquial principal permeable. Pulmones hipoinsuflados, sin imágenes de condensación, con algunas areas de atenuación en vidrio esmerilado posiblemente secundarias a la hipoventilación. Se identifican al menos 4 nódulos sólidos bilaterales, el mayor de ellos de 6mm en segmento lingular inferior. Densidades reticulares bilaterales de predominio periférico, mayor hacia ambas bases, asociado a algunas bronquiolectasias por tracción. Corazón de tamaño normal. Grandes vasos mediastínicos de trayecto y calibre normales. El tronco de la arteria pulmonar mide 28mm. Placas ateromatosas calcificadas aórticas. Se observan algunos linfonodos hiliares bilaterales aumentados de tamaño, de hasta 14mm. Linfonodos paraesofágicos de hasta 13 mm. Leve distensión del esófago Esqueleto torácico sin lesiones de aspecto agresivo.
Impresión diagnóstica: Signos de enfermedad pulmonar difusa con elementos de fibrosis, patrón posible UIP Nódulos pulmonares bilaterales de naturaleza indeterminada. Adeniopatías hiliares y mediastínicas Ateromatosis aórtica.